Antecedentes:
Neoplasia gástrica operada. Se cuenta con tomografía de Septiembre para comparar.

Hallazgos:
Tráquea y bronquios permeables, de calibre conservado. Pequeños nódulos pulmonares descritos previamente sin variaciones dos en el lóbulo superior izquierdo (imagen 48 y 50) y uno en el lóbulo medio (imagen 87). Persiste tenue vidrio esmerilado y opacidades reticulares basales, algo menos destacadas que en el estudio anterior. No se observan focos de condensación. Superficies pleurales normales. Corazón y grandes vasos sin variaciones. Persisten linfonodos mediastínicos aumentados de tamaño, el mayor de ellos paratraqueal derecho de 11 mm, sin cambios. No se identifican lesiones óseas. Cambios quirúrgicos de gastrectomía.

Impresión:
Pequeños nódulos pulmonares estables. Linfonodos mediastínicos aumentados de tamaño, sin cambios. Leve disminución de retículo y vidrio esmerilado en las bases pulmonares al comparar con estudio anterior.